Hallazgos: Tubo de traqueostomía ingresando por la escotadura supraesternal, con extremo distal en el lumen traqueal, a 52 mm de la carina. Proximal al tubo, se observa una extensa masa de aspecto neoplásico, que infiltra la laringe y el esófago. Focos parcheados de relleno alveolar y vidrio esmerilado que comprometen parte del lóbulo superior derecho, lóbulo medio y especialmente lóbulo inferior derecho. Se observan además opacidades centrolobulillares con morfología de árbol en brote, de similar distribución. A izquierda, estos hallazgos son menos prominentes, predominando en língula y segmentos basales. No hay derrame pleural ni neumotórax. Corazón de tamaño normal. Pericardio sin alteraciones. Signos tomográficos de anemia. Grandes vasos mediastínicos de trayecto y diámetro normales. Placas de ateroma calcificadas en el arco aórtico. Linfonodos paratraqueales y subcarinales de hasta 10 mm. Esqueleto torácico sin lesiones traumáticas ni infiltrativas evidentes. Numerosas imágenes hipodensas distribuidas en el parénquima hepático.
Impresión: Opacidades en vidrio esmerilado y focos de relleno alveolar, de posibe origen inflamatorio-infeccioso. Ateromatosis aórtica. Signos tomográficos de anemia. Múltiples imágenes nodulares que comprometen el parénquima hepático, sugerentes de implantes secundarios.